Tomografía computada de tórax

Descripción de hallazgos:
Árbol tráqueo-bronquial principal permeable. No se observan imágenes de condensación ni nódulos sospechosos. Superficies pleurales y pericardio sin alteraciones. Corazón de tamaño normal. Grandes vasos mediastínicos de calibre y trayecto conservado. No se observan adenopatías mediastínicas. Placas calcificadas en el arco aórtico. Esqueleto torácico sin alteraciones.

Impresión:
Examen sin evidencias de compromiso intratorácico de su enfermedad de base. Ateromatosis aórtica.